TC de tórax
Descripción de hallazgos: Tráquea y bronquios principales permeables. En el lóbulo inferior izquierdo se identifica una masa de 74 x 60 mm central que amputa el bronquio lobar inferior y las estructuras vasculares, se extiende hacia un conglomerado adenopático hiliar ipsilateral. En el mismo lóbulo se observa al menos 5 nódulos sólidos lobulados de hasta 10 mm. Focos de condensación mal delimitados peribroncovasculares en el lóbulo inferior izquierdo. Algunas opacidades focales en relación al panal de la língula. Signos de enfermedad pulmonar difusa con fibrosis, caracterizada por extensas áreas de panalización, bronquiectasias, bronquiolectasias por tracción y retículo, todas de predominio periférico. Leve enfisema pulmonar paraseptal. No se observa derrame pleural. Corazón de tamaño normal, ateromatosis coronaria. Grandes vasos mediastínicos de trayecto conservado. Dilatación del tronco de la arteria pulmonar, mide 33 mm. Ateromatosis aórtica. Adenopatías mediastínicas paratraqueales superiores e inferiores bilaterales, subcarinales y paraaórticas izquierdas, miden hasta 13 mm en su eje menor. Esqueleto torácico sin lesiones infiltrativas ni traumáticas.
Impresión: Masa pulmonar del lóbulo inferior izquierdo, de aspecto neoplásico. Focos de condensación del lóbulo inferior izquierdo. Adenopatías mediastínicas bilaterales e hiliares izquierdas. Nódulos pulmonares y opacidades focales a izquierda, de naturaleza indeterminada. Enfermedad pulmonar difusa con patrón consistente con UIP. Leve enfisema pulmonar. Dilatación del tronco de la arteria pulmonar. Ateromatosis aórtica y coronaria.